TC de tórax

Hallazgos:
Traquea y bronquios permeables, de calibre conservado. Parénquima pulmonar de estructura normal, sin focos de condensación. Atelectasia subsegmentarias bilaterales. No se observa derrame pleural. Grandes vasos de trayecto y calibre conservado. Corazón levemente aumentado de tamaño. Vía venosa con extremo en tronco braquiocefálico izquierdo. Pequeño defecto de llene en la región proximal de la vena cava y la vena yugular, lineal, con aspecto de pequeños trombos. Pericardio sin alteraciones. Linfonodos hiliares y mediastínicos de tamaño normal. Adenopatía cervical inferior izquierda.

Impresión:
Bandas atelectásicas bilaterales. Pequeños trombos en la vena yugular y vena cava proximal.